Descripción de hallazgos: Árbol traqueo bronquial principal. Grandes vasos mediastínicos de trayecto y calibre normal. No se observan linfonodos mediastínicos aumentados de tamaño. Sutura metálica en esófago distal. Pulmones bien insuflados. Pequeña banda atelectásica lineal en el lóbulo inferior derecho, sin cambios con respecto a examen previo. Nódulo de 1,3 mm de diámetro en el lobulo medio. En análisis retrospectivo, se identifica este nódulo en examen previo, y no presenta cambios. Placa pleural calcificada basal posterior derecha. Corazón de tamaño normal.
Impresión diagnóstica: Pequeño nódulo pulmonar de naturaleza indeterminada, sin cambios con respecto a examen previo.